TOMOGRAFÍA COMPUTADA DE TÓRAX

HALLAZGOS:
Artefacto de movimientos que degrada la calidad del estudio. Árbol traqueo-bronquial principal impresiona permeable, con engrosamiento bronquial difuso. Pulmones adecuadamente insuflados, con extensas condensaciones que comprometen gran parte del lóbulo medio y e inferior derechos. Áreas parcheadas de opacidades de esmerilado en el lóbulo superior derecho. Atelectasias subsegmentarias bilaterales. No se aprecian nódulos sospechosos. Superficies pleurales y pericardio sin alteraciones. Corazón de tamaño normal. Adelgazamiento apical del VI. Grandes vasos mediastínicos de trayecto y calibre normales. No se observan linfonodos mediastínicos aumentados de tamaño. Esqueleto torácico sin lesiones traumáticas ni infiltrativas evidentes. Dilatación de la vía biliar extra hepática de hasta 14 mm, sin un factor obstructivo evidente. Quistes parapiélicos izquierdos.

IMPRESIÓN:
Extensa condensaciones parenquimatosas del pulmón derecho que impresionan de origen inflamatorio - Infeccioso. Adelgazamiento apical del VI que puede estar en el contexto de una secuela isquémica miocárdica. Dilatación de la vía biliar sin un factor obstructivo evidente.